TC de tórax
Hallazgos: Examen limitado por artefacto de movimiento respiratorio. Hipoinsuflación pulmonar. Atelectasias bibasales, algo mayor a izquierda. Focos de vidrio esmerilado en las regiones mediales de los segmentos anteriores de los lóbulos superiores. No se observa nódulos pulmonares sospechosos. No se observa derrame pleural. Grandes vasos mediastínicos de calibre conservado. Catéter central derecho con extremo distal insinuado la aurícula derecha. Corazón de tamaño normal. No se observa adenopatías mediastínicas. Esqueleto sin lesiones destructivas.
Impresión: Focos de vidrio esmerilado en lóbulos superiores, que pueden ser de origen inflamatorio - infeccioso.